Informe de TC de tórax
Hallazgos: Árbol traqueo bronquial principal permeable. Como variante anatómica se observa un pequeño bronquio cardíaco emergiendo del bronquio intermediario derecho. En la región más posterior paravertebral de ambas bases pulmonares se evidencian opacidades lineales, asociado a pequeñas bronquiectasias a derecha, compatible con cambios fibróticos - residuales. En el aspecto más posterior del segmento ápico posterior del lóbulo superior izquierdo se observan unas pequeñas opacidades nodulares. No se evidencian focos de condensación pulmonar. No hay signos de derrame pleural ni neumotórax. Grandes vasos mediastínicos de calibre y trayecto conservado. Se observan algunas placas de ateroma calcificadas a nivel aórtico y coronarias. Corazón de tamaño conservado. No se evidencian adenopatías mediastínicas ni hiliares.
Impresión diagnóstica: Leves cambios fibróticos - residuales en ambas bases pulmonares. Ateromatosis cálcica aórtica y coronaria.